TC de tórax

Hallazgos:
Tráquea y bronquios de calibre normal, permeables. Han aumentado las áreas de relleno alveolar peribroncovasculares en segmentos basales del lóbulo inferior izquierdo y se ha agregado otros focos en el segmento superior del mismo lóbulo. El foco de condnesación periférico del segmento medial del lóbulo medio actualmente corresponde a vidrio esmerilado. No se han agregado lesiones nodulares pulmonares. No hay evidencias de derrame pleural. Corazón de tamaño normal. Arteria pulmonar de calibre normal. Aorta de calibre y trayecto normales, con placas de ateroma calcificadas en las paredes. No se identifica adenopatías mediastínicas ni axilares. No se identifica lesiones óseas destructivas. Hemangiomas en cuerpos vertebrales.

Impresión:
Aumento de los focos de condensación del lóbulo inferior izquierdo y resolución parcial de los focos del lóbulo medio. Dado el contexto clínico, considerar neumonía organizada. Ateromatosis aórtica.